Tomografía computada de tórax
Hallazgos: Árbol traqueo-bronquial principal permeable. Nódulos pulmonares han aumentado en tamaño y número. A modo de ejemplo la lesión ubicada en el segmento superior del lóbulo inferior derecho mide 24 mm (previo 14 mm), la lesión lingular actualmente mide 20 mm (previo 16 mm), la lesión del segmento apical del lóbulo superior derecho mide 21 mm (previo 20 mm). Se han hecho evidentes dos lesiones sólidas en el segmento apical del lóbulo superior derecho de 6 y 7 mm respectivamente (56, 78) y otra en el segmento basal posterior derecho de 7 mm (161), prácticamente imperceptibles en examen previo. Se mantienen estable el nódulos parcialmente calcificado en relación al plano de sutura apical izquierdo permanece estable de 14 mm y el nódulo basal izquierdo de similares características de 9 mm. Corazón de tamaño normal, con desplazamiento hacia anterior por gran hernia diafragmática conocida. Grandes vasos mediastínicos de trayecto y calibre normal. La adenopatía subaórtica parcialmente calcificada, ha aumentado de tamaño. No se observan otros linfonodos mediastínicos mayores de 10 mm. Catéter reservorio con extremo distal en vena cava superior. No se identifican lesiones óseas destructivas en el esqueleto torácico. Secuelas de fracturas costales sin cambios.
Impresión diagnóstica: Aumento de tamaño de las metástasis pulmonares y adenopatía mediastínica.